Informe de TC de tórax

Descripción de hallazgos:
Adecuado contraste de arteria pulmonar y ramas segmentarias. Defectos de llene compatibles con trombos que comprometen la rama derecha de la arteria pulmonar y todas las ramas lobares y segmentarias derechas, a excepción del segmento lateral del lóbulo medio. A izquierda, existe un defecto de llene en la rama para el segmento anterior del lóbulo superior. Arteria pulmonar mide 27 mm en el tronco. Leve cardiomegalia global, con desviación de septo y con relación VD/VI mayor a 1. Marcapasos subcutáneo izquierdo, con electrodos en aurícula y ventrículo derecho. Trombo de 11 mm intraventriculo derecho, por debajo de la tricúspide. Aorta de calibre normal, con placas de ateroma parietales. Árbol tráqueo-bronquial principal permeable. Leve engrosamiento parietal y contenido endoluminal en la periferia del bronquio para el segmento basal lateral del lóbulo inferior derecho. Áreas de atenuación en vidrio esmerilado en ambos campos pulmonares, más acentuadas en el lóbulo superior izquierdo. Atelectasias subsegmentarias basales izquierdas. Imagen quística de 22 mm en el lóbulo inferior izquierdo. Sugerente de broncocele. Nódulo calcificado de 2 mm en segmento superior del lóbulo inferior izquierdo, benigno. No se observa derrame pleural ni neumotórax. No se observa linfonodos mediastínicos aumentados de tamaño. Linfonodos calcificados prevascular e hiliares izquierdos. Nódulos tiroideos derechos. Múltiples imágenes quísticas hepáticas y renales bilaterales. Hernias diafragmáticas posteriores bilaterales, con contenido adiposo. Divertículos de colon sin signos de complicación.

Impresión diagnóstica:
Tromboembolismo pulmonar bilateral según lo descrito, con signos de sobrecarga y un trombo en el ventrículo derecho. Leve cardiomegalia. Atenuación en mosaico del parenquima pulmonar, mayores a izquierda, posiblemente secundarias a fenómenos obliterativos de vía aérea. Bocio nodular. Quistes hepáticos y renales bilaterales.